Hallazgos:
Tráquea y bronquios principales permeables. Persiste un nódulo de 3 mm en segmento superior del lóbulo inferior izquierdo, que impresiona calcificado. No han aparecido nuevos nódulos pulmonares. No hay áreas de condensación, ni masas pulmonares. Pequeñas bulas en los lóbulos superiores. En mediastino no observo adenopatías, el corazón y los grandes vasos se ven de calibre normal. No hay derrames pleural ni pericárdico. No se demostró lesiones óseas.

Impresión:
Examen sin evidencias de diseminación torácica de primario conocido, pequeño granuloma calcificado del lóbulo inferior izquierdo, estable.